INFORME DE TC DE TÓRAX
HALLAZGOS: Árbol tráqueo-bronquial principal permeable. Grandes vasos mediastínicos de trayecto y calibre normal. Se observan calcificaciones parietales en Aorta y coronaria izquierda. Pulmones bien insuflados, sin imágenes de condensación. Nódulo de 3 mm en el segmento anterior del LSD No se observa derrame pleural. No se observa linfonodos mediastínicos aumentados de tamaño. Corazón de tamaño normal. En tiroides se observan dos nódulos hipodensos, de hasta 11 mm.
IMPRESIÓN: Pequeño nódulo derecho, posiblemente benigno. Ateromatosis calcica de la aorta y coronaria izquierda. Nódulos tiroideos.